TOMOGRAFÍA COMPUTADA DE TÓRAX

HALLAZGOS:
Árbol traqueo-bronquial principal permeable. Pulmones con moderado enfisema de predominio paraseptal, con algunas bulas apicales bilaterales. Atelectasia parcial del lóbulo superior derecho, con algunas bronquiolectasias, pequeñas calcificaciones y engrosamiento pleural asociado. Nódulo sólido de 17 mm, de bordes espiculados en el segmento basal posterior del LII. Nódulos de 4 mm en el segmento superior y de 5 mm en el segmento basal lateral del lóbulo inferior izquierdo (imágenes 119 y 201). Superficies pleurales sin alteraciones. Corazón de tamaño normal. Leve derrame pericárdico. Calcificaciones en arterias coronarias. Dilatación del arco aórtico y de la aorta descendente torácica hasta 35 mm. Restantes vasos mediastínicos de trayecto y calibre normales. Calcificaciones parietales aórticas. No se observa linfonodos mediastínicos aumentados de tamaño. Esqueleto torácico sin lesiones. Pequeña hernia hiatal por deslizamiento. Calcificaciones puntiformes en el seno renal derecho. Pequeños divertículos en colon descendente, sin signos de complicación.

IMPRESIÓN:
Nódulo pulmonar sospechoso en LII. Pequeños nódulos sólidos en lóbulo inferior izquierdo de naturaleza indeterminada. Moderado enfisema pulmonar. Atelectasia cicatricial parcial del lóbulo superior derecho. Dilatación aórtica. Ateromatosis aortocoronaria. Leve derrame pericárdico. Nefrolitiasis derecha no obstructiva.